Hallazgos:
Arbol tráqueo bronquial principal permeable con presencia de secreciones. Han aparecido múltiples imágenes en vidrio esmerilado en ambos campos pulmonares que respecto a examen previo han aumentado francamente, lo que se asocia a discreto engrosamiento septal. Persiste colección de paredes definidas en el plano pleural adyacente al LI derecho, sin cambios. Masa pulmonar derecha con densidad de partes blandas que amputa el segmento posterior del lóbulo inferior derecho, sin cambios respecto a examen previo, mide aproximadamente 4,8 cm. No se observa derrame pericárdico. Corazón de tamaño normal, presencia de calcificaciones parietales en arterias coronarias. Grandes vasos mediastínicos de trayecto conservado. El tronco de la arteria pulmonar levemente dilatado, midiendo 40 mm., la aorta ascendente mide 39 mm., presentando calcificaciones parietales marginales a nivel del cayado y aorta torácica. Múltiples adenopatías paratraqueales, subaorticas y retrocrurales presentes en examen anterior, sin cambios significativos. Esqueleto torácico sin lesiones. Catéter de quimioterapia con su extremo distal en tronco venoso braquio cefálico izquierdo.

Impresión:
Lesión sólida de aspecto neoplásico en lóbulo inferior pulmón derecho, sin cambios. Patrón difuso en vidrio esmerilado en franco aumento respecto a estudio previo, plantea reacción a drogas v/s infección por germen oportunista, como principales diagnósticos diferenciales. Colección pleural derecha estable. Múltiples adenopatías mediastínicas, sin cambios respecto a examen previo. Ateromatosis aórtica.